HALLAZGOS:
Tráquea y bronquios principales de bifurcación de calibre normal, permeables. Discretos focos en vidrio esmerilado peribroncovascular en relación a bronquiolos de segmento de ambos lóbulos inferiores, con mayor compromiso del lóbulo inferior derecho. Bandas parenquimatosas atelectásicas en ambos lóbulos inferiores. No se identifican áreas de condensación ni lesiones nodulares pulmonares. No hay evidencias de derrame pleural. Corazón de tamaño normal. Arteria pulmonar de calibre conservado. Aorta de calibre y trayecto normales, con placas de ateroma calcificadas en las paredes. Calcificaciones en arterias coronarias. Gruesas calcificaciones valvulares aórticas. Raíz aórtica de 46 mm. Vena cava superior permeables. Troncos vasculares supraaórticos de calibre normales. No se identifican adenopatías mediastínicas ni axilares. Discreto ascenso la unión esofagogástrica, con caracteres de hernia. No hay evidencia de lesiones óseas destructivas. Pared torácica sin lesiones. Osteopenia difusa. Cambios degenerativos dorsolumbares.

IMPRESIÓN:
Focos de vidrio esmerilado peribronquiales de predominio en el lóbulo inferior derecho de aspecto inflamatorio. Atelectasias subsegmentarias bibasales. Pequeña hernia de hiato por deslizamiento. Valvulopatía aórtica. Dilatación de la raíz aórtica asociada.